TC de tórax

Hallazgos:
Árbol traqueo-bronquial principal permeable. No se observa imágenes de condensación. Nódulo pulmonar en el lóbulo medio de 4 mm, sin cambios (imagen 165). Ha aparecido un nódulo vidrio esmerilado en el segmento basal posterior del lóbulo inferior derecho de aproximadamente 22 mm (imagen 229). Superficies pleurales y pericardio sin alteraciones. Corazón de tamaño normal. Grandes vasos mediastínicos de calibre y trayecto normales. No se observa linfonodos mediastínicos aumento de tamaño. Esqueleto torácico sin lesión traumática ni destructiva. Pequeña hernia de la pared abdominal de la línea media supraumbilical, con contenido adiposo, sin signos de complicación. Clip metálico subdiafragmático izquierdo.

Impresión:
Pequeño nódulo pulmonar del lóbulo medio, sin cambios. Aparición de nódulo en vidrio esmerilado en el lóbulo inferior derecho, de naturaleza indeterminada. Se sugiere controlar en 6-12 meses.